TOMOGRAFÍA COMPUTADA DE TÓRAX
HALLAZGOS: Vía aérea central principal permeable. Pulmón derecho de menor volumen, presenta opacidades lineales y en banda de aspecto residual. Pulmón izquierdo bien insuflado, no hay focos de condensación. Opacidad alargada en el segmento ápico posterior del lóbulo superior izquierdo, de aspecto impactación mucosa bronquial. No se observan lesiones pulmonares cavitadas. Neumotórax derecho de moderada cuantía. En su aspecto superior se observa contenido hidroaéreo. Hojas pleurales difusamente engrosadas de patrón lineal, con elementos metálicos conformando un trayecto en su aspecto posterior, concordante con el antecedente de herida por proyectil. Tubo de drenaje pleural ingresando por un espacio intercostal inferior derecho y con extremo distal en el aspecto superior del pulmón colapsado. En su aspecto distal se observa abundante contenido endoluminal. Grandes vasos mediastínicos de trayecto conservado. Arteria pulmonar prominente, mide hasta 31 mm. Corazón de tamaño normal. No se observan adenopatías hiliares ni mediastínicas. Esqueleto óseo sin lesiones destructivas. Elemento de fijación de la columna dorsal con tornillos transpediculares de vértebras dorsales medias y bajas. Pequeños cálculos calcificados en la vesícula.
IMPRESIÓN DIAGNÓSTICA: Engrosamiento difuso de la pleura, neumotórax y leve cantidad de líquido organizado en la cavidad pleural a derecha, asociado a disminución de volumen de ese campo pulmonar. Colelitiasis.